TC DE TÓRAX

HALLAZGOS:
Tráquea y bronquios principales permeables. Estructuras vasculares mediastínicas de trayecto y calibre normales. No se observan nódulos pulmonares sospechosos. Pequeño linfonodo intrapulmonar en relación a la cisura mayor a izquierda (imagen 89), sin cambios con respecto a examen previo. Corazón de tamaño normal. Pericardio fino.

IMPRESIÓN:
Sin hallazgos sugerentes de diseminación intratorácica de su enfermedad de base.